HALLAZGOS: Árbol tráqueo-bronquial principal permeable. Cambios post quirúrgicos secundarios a lobectomía inferior derecha. No se observan focos de condensación. El nódulo sólido de segmento apicoposterior del lóbulo superior izquierdo conocido actualmente mide 21 mm (imagen 87). Previamente medía 16 mm, y en su aspecto anterior han aparecido dos nódulos de 5,5 mm, uno sólido (imagen 94) y otro en vidrio esmerilado (imagen 90). Persisten los nódulos pulmonares sólidos bilaterales de distribución aleatoria, todos ellos de 6 mm o menos, sin cambios significativos. Sutura metálica en relación al parénquima pulmonar basal derecho. Persiste el derrame pleural derecho de leve cuantía, sin cambios. No se observa derrame pericárdico. Corazón de tamaño normal. Grandes vasos mediastínicos de trayecto calibre normales. El tronco arteria pulmonar mide 22 mm. La arteria pulmonar derecha impresiona estar improntada en su segmento próxima por tejido extraluminal, posiblemente post quirúrgico. Ateromatosis aórtica. No se observa linfonodos mediastínicos aumentados de tamaño. Trombosis crónica de las venas yugular interna y braquiocefálica izquierdas. Persisten nódulos tiroideos bilaterales, no presentan cambios. Esqueleto torácico sin lesiones de aspecto infiltrativo.
IMPRESIÓN: Aumento de tamaño del nódulo pulmonar del LSI. El resto de los nódulos pulmonares no presentan cambios. Mínimo derrame pleural derecho sin cambios.